Tomografía computada de tórax
Descripción de hallazgos: Examen técnicamente adecuado, con buena opacificación de la arteria pulmonar y sus ramas. No se observan defectos de llene en el árbol arterial pulmonar compatibles con trombos. Tronco de la arteria pulmonar de 27 mm de diámetro. Cámaras cardiacas de tamaño conservado, con relación VD/VI < 1. No se identifica derrame pericárdico. Grandes vasos mediastínicos de trayecto y calibre normales. Calcificaciones parietales aórticas. No se observan linfonodos mediastínicos aumentados de tamaño. Moderado de derrame pleural bilateral. Árbol traqueo-bronquial principal permeable. Engrosamiento parietal bronquial difuso. Tenues opacidades nodulares en vidrio esmerilado de distribución peribroncovascular, de predominio hacia los ápices pulmonares. Engrosamiento liso de los septos interlobulillares bilaterales de predominio de las bases y ápices pulmonares. Esqueleto torácico sin lesiones traumáticas ni infiltrativas evidentes.
Impresión diagnóstica: Examen sin evidencias de tromboembolismo pulmonar. Signos de edema pulmonar asociados a moderado derrame pleural bilateral. Ateromatosis aórtica.